INFORME DE TC DE TÓRAX
HALLAZGOS: Examen técnicamente adecuado, con buena opacificación de la arteria pulmonar y sus ramas. No se observan defectos de llene en el árbol arterial pulmonar compatibles con trombos. Tronco de la arteria pulmonar de 24 mm de diámetro. Cámaras cardiacas de tamaño conservado, con relación VD/VI < 1. Calcificación del anillo mitral. Grandes vasos mediastínicos sin alteraciones. No se observan linfonodos mediastínicos aumentados de tamaño. Múltiples clips quirúrgicos en mediastino. Superficies pleurales y pericardio sin alteraciones. Árbol traqueo-bronquial principal permeable. Pulmones adecuadamente insuflados, sin imágenes de condensación ni nódulos. Atelectasias subsegmentarias en el segmento anterior de lóbulo superior izquierdo y en los segmentos basales del lóbulo inferior derecho. Moderada cantidad de enfisema centroacinar y leve cuantía de enfisema paraseptal. Esqueleto torácico con múltiples cambios degenerativos y una imagen sugerente de hemangioma en el cuerpo vertebral de T3. Alambres de esternotomía continuos. Riñón derecho disminuido de tamaño y grosor del parénquima, especialmente en su tercio superior, ascendido por ascenso del hemidiafragma y con doble sistema pieloureteral. Presenta algunas calcificaciones parenquimatosas y vasculares, sin nefrolitiasis evidente. Riñón izquierdo bien situado, de forma y tamaño normales.
IMPRESIÓN: Examen sin evidencias de tromboembolismo pulmonar. Enfisema pulmonar bilateral. Disminución de tamaño del riñón derecho con algunas cicatrices parenquimatosas.